TC de tórax
Antecedentes clínicos de distress respiratorio. No se cuenta con tomografías previas. Hallazgos. Examen limitado por artefacto de movimiento respiratorio, especialmente en las bases, por lo que no es posible evaluar en detalle el parénquima pulmonar a este nivel. Tráquea y bronquios de calibre normal, permeables. Tubo endotraqueal en posición alta, a 64 mm de la carina. Vidrio esmerilado pulmonar difuso asociado a pequeños focos de condensación, mayores a derecha. Engrosamiento pleuropulmonar anterosuperior en el lóbulo superior derecho, con leve dilatación bronquiolar, posiblemente secuelas actínicas. No hay evidencias de neumotórax ni derrame pleural. Corazón de tamaño normal. Leve cantidad de líquido pericárdico. Calcificaciones en arterias coronarias Arteria pulmonar de calibre normal. Leve dilatación del arco aórtico hasta 35 mm. Calcificaciones parietales aórticas y en troncos supraaórticos. Reservorio de quimioterapia, con extremo distal de catéter en la unión cavo atrial y catéter yugular interno derecho con extremo en vena cava superior. No se identifica adenopatías en mediastino. No se observa lesiones óseas destructivas. Pectus excavatum , con índice de Haller de aproximadamente 6,1, el esternón impronta la aurícula derecha. Sonda enteral avanzada abdomen.
Impresión: Vidrio esmerilado difuso bilateral, que puede ser de origen inflamatorio o estar en contexto de distress respiratorio. Ateromatosis aortocoronaria. Pectus excavatum. Tubo traqueal en posición alta.